Informe de TC de tórax

Descripción de hallazgos:
Tráquea y bronquios principales permeables, con secreciones endoluminales periféricas. Traqueocele posterolateral derecho, sin cambios. No se observan focos de condensación en el parénquima pulmonar. El nódulo pulmonar sólido de mayor tamaño, localizado en segmento anterior del lóbulo superior derecho, ha disminuido de tamaño, ahora mide 10 mm de diámetro (anteriormente 16 mm) (Imagen 107). El resto de nódulos pulmonares sólidos bilaterales, se mantienen de similar tamaño, menores a 10 mm. Atelectasias pulmonares subsegmentarias en ambos lóbulos inferiores. Superficies pleurales y pericardio sin alteraciones. Corazón de tamaño normal. Grandes vasos mediastínicos permeables y de calibre conservado. Ateromatosis parcialmente calcificada del arco aórtico. Adenopatías mediastínicas, la mayor paratraqueal anterior derecha, persiste de 16 mm de diámetro, sin cambios. Nódulo hipervascular costo-vertebral derecho entre la segunda y tercera costillas, del mismo tamaño que en estudio anterior (21 mm en su eje longitudinal). El nódulo infraespinoso derecho ha disminuido de tamaño hasta 4 mm. El nódulo subescapular se observan de igual tamaño a estudio previo (10 mm)

Impresión:
Disminución del tamaño del nódulo del lóbulo superior derecho y del nódulo infraespinoso ipsilateral. El resto de nódulos y adenopatías se mantiene de tamaño similar. Ateromatosis aórtica.